Tomografía computada de tórax

Descripción de hallazgos:
Examen técnicamente adecuado, con buena opacificación de la arteria pulmonar y sus ramas. No se observan defectos de llene en el árbol arterial pulmonar compatibles con trombos. Tronco de la arteria pulmonar de 28 mm de diámetro. Cámaras cardiacas de tamaño conservado, con relación VD/VI < 1. Calcificaciones de arterias coronarias Leve derrame pericardico Grandes vasos mediastínicos sin alteraciones.Aorta ascendente mide 30 mm y descendente 24 mm. Placas de ateromas calcificadas marginales. Linfonodos aumentados de tamaño paratraquiales inferiores , subcarinales e hiliares de hasta 14 mm Derrame pleural loculado bilateral, con aumento de grosor y realce de las hojas pluerales , mayor a izquierda, ademas se evidencia aumento de la densidad del derrame pleural basal izquierdo , que podria corresponder a coagulos de sangre. Árbol traqueo-bronquial principal permeable. Foco de condensación de segmento posterior LSD y en el lóbulo inferior izquierdo, posiblemente atelectasia pasiva. Aumento en la atenuación el tejido adiposo en region toraxica inferior izquierda Cateter venoso subclavio izquierdo con extremo distal en Cánula de gastrectomía bien posicionada

Impresión:
Examen sin evidencias de tromboembolismo pulmonar. Derrame pleural bilateral, complicado con loculaciones según lo descrito y ademas presenta en el derrame pleural en LII con densidad hematica. Foco de condensación segmento posterior LSD y segmento basal posterior LII sin cambios significativos respecto a examen previo Linfonodos mediastinicos aumentados de tamaño Ateromatosis aortica y coronaria Leve derrame pleural